TC DE TÓRAX

HALLAZGOS:
Tráquea y bronquios permeables, de calibre normal. Parénquima pulmonar de estructura conservada, sin focos de condensación ni nódulos. Superficies pleurales normales. Grandes vasos mediastínicos de aspecto y calibre normal. Corazón de tamaño normal. Pericardio sin alteraciones. Linfonodos hiliares y mediastínicos normales. Estructura ósea, planos musculares y adiposos sin alteraciones.

IMPRESIÓN:
Examen sin hallazgos de significado patológico.